Tomografía computada de tórax

Hallazgos:
Tráquea y bronquios permeables. No se observan focos de condensación ni nódulos mayores de 3 mm. Tenue aumento de densidad del parénquima con focos de vidrio esmerilado de distribución peribronquial y periférica bilateral. No se observa derrame pleural. Aorta torácica trayecto y calibre conservado. En el territorio vascular pulmonar no se observan defectos de llene que sugieran trombos. El tronco de la arteria pulmonar de calibre normal, mide 28 mm. Corazón de tamaño normal. La relación VD - VI es menor de 1. No se observan adenopatías hiliares o mediastínicas. Linfonodos cervicales inferiores y axilares normales. Estructura ósea sin lesiones destructivas o infiltrativas.

Impresión diagnóstica:
Examen sin hallazgos sugerentes de tromboembolismo pulmonar. Opacidades en vidrio esmerilado bilaterales, con mayor probabilidad un compromiso inflamatorio.